Hallazgos:
Tronco arterial pulmonar de calibre normal, aunque sus ramas están discretamente dilatadas en el origen. Corazón de tamaño aumentado de forma global. Calcificaciones coronarias. No se observa derrame pericárdico. Aorta torácica de calibre normal, con placas de ateroma parcialmente calcificadas. Arteria subclavia izquierda y tronco braquiocefálico derecho con placas calcificadas. Han disminuido de tamaño las adenopatías cervicales inferiores izquierdas, subaórticas, prevasculares, paratraqueales inferiores derechos, subcarinales e hiliares derechas, En control actual las mediastínicas de mayor tamaño miden hasta 11 mm. Las adenopatías axilares bilaterales también muestran significativa disminución de tamaño, p.ej. la adenopatía axilar derecha de 19 mm descrita en control previo ahora mide 7 mm. Se han agregado adenopatías hiliares en relación al segmento apical del lóbulo superior derecho. Derrame pleural bilateral moderado, mayor a derecha, con densidad de agua. Significativa regresión de los engrosamientos pleurales nodulares bilaterales, persistiendo solo uno en relación al lóbulo superior derecho. Vía aérea principal permeable. No se observan imágenes de condensación. Aumento del componente atelectásico, actualmente con atelectasia lobar de ambos lóbulos inferiores. Leve enfisema pulmonar de predominio paraseptal, sin cambios. En control actual ya no es evidente la opacidad nodular peribroncovascular en vidrio esmerilado del segmento posterior del lóbulo superior derecho. Esqueleto torácico sin lesiones infiltrativas evidentes. Resto del estudio sin cambios.

Impresión diagnóstica:
Moderado derrame pleural bilateral, con atelectasia de ambos lóbulos inferiores. Significativa regresión de los engrosamientos pleurales bilaterales. Disminución de tamaño de las adenopatías mediastínicas y axilares bilaterales, así como también de las hiliares derechas. Se ha agregado una adenopatía hiliar en el segmento apical de lóbulo superior derecho La opacidad nodular focal del lóbulo superior derecho ya no es evidente en control actual. Leve enfisema pulmonar sin cambios. Cardiomegalia. Ateromatosis aortocoronaria y de vasos supraaórticos.